INFORME DE TC DE TÓRAX
DESCRIPCIÓN DE HALLAZGOS: Tráquea y bronquios permeables. Pulmones hipoinsuflados. Ha disminuido derrame pleural izquierdo al comparar con estudio anterior. En la base de este lado se observa un catéter de drenaje. El derrame pleural derecho persiste de similar cuantía, con signos de tabicación. Atelectasia pasiva en lóbulos inferiores asociado al derrame. Foco de condensación del LII, asociado a vidrio esmerilado que se extiende también a la región posterior del lóbulo superior izquierdo, con aspecto de un compromiso infeccioso. Engrosamiento de septos interlobulillares en la regiones superiores, sugerente de edema intersticial. Corazón y grandes vasos sin variaciones. Vía venosa con extremo en vena cava superior. Linfonodos mediastínicos levemente aumentados de tamaño.
IMPRESIÓN: Derrame pleural derecho tabicado, sin cambios. Disminución del derrame pleural izquierdo. Condensación en el LII sospechoso de un foco infeccioso que no estaba presente en el estudio previo. Signos de edema pulmonar intersticial.